Tomografía computada de tórax

Hallazgos:
Examen técnicamente adecuado, con buena opacificación de la arteria pulmonar y sus ramas. No se observan defectos de llene en el árbol arterial pulmonar compatibles con trombos. Tronco de la arteria pulmonar de 21 mm de diámetro. Cámaras cardiacas de tamaño conservado, con relación VD/VI < 1. Grandes vasos mediastínicos sin alteraciones. Tenues placas de ateroma calcificadas en aorta ascendente, descendente y arco aórtico. No se observan linfonodos mediastínicos aumentados de tamaño. Árbol traqueo-bronquial principal permeable. No se observa imágenes de condensación Nódulo pulmonar solido con halo de vidrio esmerilado, de hasta 4 mm, en el segmento apical del LSD (imagen 127), no visualizado en examen previo Leve enfisema bilateral de distribución centrolobulillar. Atelectasias subsegmentarias en el LM Moderado derrame pleural bilateral, mayor a izquierda, de densidad liquida, tabicada, asociado a atelectasias pasivas de los segmentos basales de ambos lóbulos inferiores. Disminución de altura de los cuerpos vertebrales T7-8, sugerente de fractura por aplastamiento.

Impresión:
Examen sin evidencias de tromboembolismo pulmonar. Moderado derrame pleural bilateral, asociado a atelectasias pasivas de los segmentos basales de ambos lóbulos inferiores. Leve derrame pericárdico. Nódulo pulmonar solido, de aspecto indeterminado Enfisema pulmonar Fracturas por aplastamiento de los cuerpos vertebrales T7-8.